TC de tórax

Descripción de hallazgos:
Vía aérea principal permeable. No se observa condensaciones. Atelectasia parcial del lóbulo medio y lóbulo inferior derecho. Bandas atelectásicas basales izquierdas. Nódulo sólido adosado a la cisura menor de 4 mm. Derrame pleural derecho moderado, con densidad de agua y sin signos de loculación. Líquido laminar pleural izquierdo. No se observa neumotórax. Leve enfisema pulmonar paraseptal. Grandes vasos mediastínicos permeables y de calibre normal. Corazón de tamaño normal, no se observa derrame pericárdico. Linfonodos paracardíacos derechos levemente aumentados de tamaño hasta 9 mm y en las cadenas mamarias internas de hasta 6 mm. Sin lesiones óseas de carácter agresivo.

Impresión:
Moderado derrame pleural derecho no complicado. Adenopatías paracardíacas derechas y en cadenas mamarias internas. Leve enfisema pulmonar.